Informe de TC de tórax

Descripción de hallazgos:
Tráquea y bronquios principales permeables. Atelectasia de los segmentos basales de lóbulo inferior izquierdo. Atelectasia subsegmentaria del lóbulo medio. Pulmón derecho adecuadamente insuflado. No se observan focos de condensación, derrame pleural ni neumotórax. Placa pleural calcificada aislada en el tercio medio del campo pulmonar izquierdo. Nódulo sólido de 3 mm en el lóbulo superior derecho (imagen 55 de la serie 2). Nódulo sólido de 3 mm en el lóbulo medio (imagen 185, serie 2). Superficie pericárdica sin alteraciones. Corazón de tamaño normal. Grandes vasos mediastínicos de calibre y trayecto conservado. No se observan linfonodos mediastínicos mayores de 10 mm de diámetro menor. Calcificación lineal en el aspecto superior del arco costal posterior de la sexta costilla derecha ¿post-traumática?

Impresión:
Atelectasia de los segmentos basales del lóbulo inferior izquierdo. Atelectasia subsegmentaria del lóbulo medio. Placa pleural calcificada aislada en el tercio medio del campo pulmonar izquierdo, calcificación lineal en el aspecto superior del 6to arco costal. ¿Secuelas post-traumáticas? Nódulos sólidos pulmonares de aspecto indeterminado.